TC de tórax

Hallazgos:
Vía aérea principal permeable. No se observa condensaciones ni nódulos pulmonares de carácter sospechoso. No se observa derrame pleural ni adenopatías. Linfonodo retrotraqueal de 7 mm, sin cambios. Grandes vasos mediastínicos permeables, con dilatación de la aorta, la porción ascendente mide 43 mm. Placas de ateroma predominantemente hipodensas parietales aórticas. Corazón de tamaño normal, con calcificaciones coronarias. No se observa derrame pericárdico. Hernia hiatal por deslizamiento. Sin lesiones óseas de carácter destructivo. Se ha retirado el reservorio quimioterapia.

Impresión:
Sin evidencia de diseminación torácica. Dilatación de aorta ascendente. Ateromatosis aortocoronaria. Hernia hiatal.